Informe de TC de tórax

Hallazgos:
Ha disminuido significativamente el derrame pleural bilateral, a derecha es laminar y a izquierda leve. Drenaje multipropósito en el aspecto posterolateral del espacio pleural izquierdo, algunas burbujas de gas asociadas. No se observa focos de condensación. Disminución de las atelectasias de los lóbulos inferiores. Signos de edema intersticial basal en el pulmón izquierdo. Estructuras del mediastino sin cambios. Resto del examen sin nuevos hallazgos relevantes que consignar.